TC de tórax

Descripción de hallazgos:
Árbol tráqueo-bronquial principal permeable. Grandes vasos mediastínicos de trayecto y calibre normal. Pulmones bien insuflados, sin sombras de condensación ni nódulos. No se observa derrame pleural. No se observa linfonodos mediastínicos aumentados de tamaño. Corazón de tamaño normal. Moderada dilatación focal en el tercio medio del esófago donde se observa un clip metálico, de similares características que en estudio previo. Esqueleto torácico sin alteraciones.

Impresión:
Dilatación esofágica focal sin modificaciones con respecto a estudio previo.